Informe de TC de tórax

Descripción de hallazgos:
Se logra adecuada opacificación de la arteria pulmonar y aorta torácica. La aorta presenta los siguientes diámetros: - plano valvular 26 mm. - seno valsalva: 47 mm. - aorta ascendente proximal: 47 mm - aorta ascendente distal: 40 mm - arco aórtico distal: 27 mm - istmo: 21 mm - Aorta descendente proximal de 34 mm - Aorta descendente distal de 21 mm Troncos supraaórticos permeables. Como variante la carótida izquierda nace de un tronco común con la arteria innominada. El tronco de la arteria pulmonar mide 23 mm. Árbol tráqueo-bronquial principal permeable. Pulmones bien insuflados, sin sombras de condensación ni nódulos. No se observa derrame pleural. No se observa linfonodos mediastínicos aumentados de tamaño. Corazón de tamaño normal. Calcificaciones en los velos de la válvula aortica.

Impresión:
Dilatación aneurismática de aorta ascendente. Calcificación valvular aórtica.